INFORME DE TC DE TÓRAX
HALLAZGOS: El origen de las arterias coronarias es normal. El score de calcio coronario es de 788 UA. Las principales calcificaciones se identifican en relación a la DA y circunfleja. Algunas calcificaciones también se observan en el tercio proximal de la CD. Corazón de tamaño normal. Pericardio sin alteraciones. Grandes vasos mediastínicos de trayecto y calibre conservados. Parénquima pulmonar sin focos de condensación ni nódulos sospechosos. No se observan adenopatías mediastínicas.
IMPRESIÓN: Medición del coronario de 788 U Agatston, en percentil 99 para la edad, lo que traduce alto riesgo de lesiones obstructivas en pacientes sintomáticos.